TOMOGRAFÍA COMPUTADA DE TÓRAX
HALLAZGOS: Árbol traqueobronquial principal permeable, se observa algunas secreciones adosadas a la pared la tráquea que se movilizan tras la maniobra tusiva. Pulmones adecuadamente insuflados, presentando enfisema leve de distribución centrolobulillar y paraseptal y predominio en lóbulos superiores. No se demostró nódulos ni otras opacidades pulmonares sospechosas. Corazón y vasos mediastino de calibre y trayecto normal, no hay adenopatías mediastínicas, ateromatosis leve de la aorta torácica. Cambios degenerativos disco vertebrales dorsales bajos. Superficies pleurales sin alteraciones, no observo derrame pleural ni pericárdico.
IMPRESIÓN: Enfisema pulmonar leve. Ateromatosis de la aorta torácica.